Hallazgos:
Tráquea y bronquios permeables. Opacidad nodular apical derecha sin cambios al comparar con estudio anterior. No se observan nódulos sospechosos. Cambios quirúrgicos en el lóbulo inferior izquierdo. No se observa derrame pleural. Grandes vasos del mediastino y corazón sin cambios. Catéter venoso con extremo en vena cava superior. No se observan signos de trombosis. Linfonodos hiliares y mediastínicos de tamaño normal.

Impresión:
Examen sin cambios al comparar con estudio anterior.